Informe de TC de tórax
Descripción de hallazgos: Se logra adecuado contraste a nivel de arteria pulmonar y ramas segmentarias. No se observan defectos de llene en el árbol arterial pulmonar compatibles con trombos. Tronco de la arteria pulmonar de 23 mm de diámetro. Cámaras cardiacas de tamaño conservado, con relación VD/VI < 1. Árbol tráqueo-bronquial principal permeable. Grandes vasos mediastínicos de trayecto y calibre normal. Pulmones levemente hipoinsuflados. Focos de condensación bibasales, con desplazamiento de la cisura. Atelectasias subsegmentarias en segmento lingular inferior y lóbulo medio. Pequeña opacidad parenquimatosa en el segmento posterior del LSD. Leve derrame pleural derecho, con un bolsillo a nivel de la cisura mayor. No se observa linfonodos mediastínicos aumentados de tamaño. No se observa derrame pericárdico.
Impresión diagnóstica: Examen sin evidencias para tromboembolismo pulmonar. Leve derrame pleural derecho. Focos de condensación bibasales, probablemente atelectásicos.